INFORME DE TC DE TÓRAX
HALLAZGOS: Se logra adecuado contraste a nivel de arteria pulmonar y ramas segmentarias. Persiste el defecto de llene compatible con trombo en la rama segmentaria basal anterior del LID. Arteria pulmonar a nivel de la bifurcación de calibre normal. Cámaras cardiacas de tamaño normal, sin desviación de septo y con relación VD/VI menor a 1. Árbol tráqueo-bronquial principal permeable. Placas ateromatosas aorto coronarias calcificadas. Ha aumentado de cuantía el derrame pleural bilateral, persistiendo las atelectasias pasivas bibasales. Resto sin cambios.
IMPRESIÓN: Tromboembolismo pulmonar segmentario basal derecho, sin evidencias de sobrecarga del ventrículo derecho. Moderado derrame pleural bilateral, de mayor cuantía que en examen previo. Resto sin cambios.